Informe de TC de tórax

Antecedentes clínicos:
Distress respiratorio. Neumonía por Legionella.

Hallazgos:
Tubo traqueal bien situado. Focos de condensación con disminución de volumen en ambos lóbulos inferiores y región posterior en el lóbulo superior derecho. Se asocian a focos de aumento atenuación en vidrio esmerilado en los lóbulos superiores que ocupan la regiones medias y/o anteriores, mayor a derecha. Atelectasia en la región inferior del lóbulo medio adyacente al diafragma. No se observa derrame pleural. Vía venosa en vena cava superior. Aorta torácica y arteria pulmonar de calibre conservado. Corazón de tamaño normal. No se observan adenopatías hiliares o mediastínicas. Estructura ósea sin lesiones destructivas o infiltrativas. Cambios degenerativos de columna dorsal

Impresión diagnóstica:
Extenso compromiso parenquimatoso de condensación y vidrio esmerilado bilateral concordante con el antecedente clínico.